TC de tórax
Hallazgos: Adecuado contraste de arteria pulmonar en ramas principales. Finos defectos de llene lineales endoluminales adheridos a la pared en ramas arteriales pulmonares segmentarias y subsegmentarias del lóbulo superior derecho, língula y lóbulos inferiores, sugerentes de restos de trombos antiguos. No se observa imágenes sugerentes de trombos de aspecto agudo. Tronco de la arteria pulmonar de calibre normal. Cámaras cardíacas de tamaño conservado, con una relación VD/VI menor a 1. Calcificaciones en arterias coronarias. Aorta torácica de calibre normal. Algunos linfonodos supraclaviculares izquierdos de hasta 7 mm. Linfonodos mediastínicos de tamaño conservado. Vía aérea principal permeable. No se observan focos de condensación. Fenómenos atelectásicos de los lóbulos inferiores. Enfisema paraseptal y centrolobulillar bilateral de predominio en los lóbulos superiores. Tenue patrón de atenuación en mosaico pulmonar bilateral, más acentuado en los lóbulos inferiores, con disminución del número de estructuras vasculares en las áreas de pulmonares hipodensas. No se observa derrame pleural ni neumotórax. Pequeña hernia hiatal por deslizamiento y hernia diafragmática posterior izquierda con contenido adiposo. No se visualiza la glándula tiroides.
Impresión: Tromboembolismo pulmonar bilateral segmentario y subsegmentario de aspecto antiguo. Patrón de atenuación en mosaico pulmonar bilateral que pudiera estar en contexto de TEP crónico. Enfisema pulmonar. Ateromatosis coronaria.